TC de tórax

Descripción de hallazgos:
Árbol traqueo-bronquial principal permeable. Pulmones adecuadamente insuflados, sin imágenes de condensación. Algunos nódulos poligonales subpleurales de hasta 9mm, que impresionan como linfonodos. Superficies pleurales y pericardio sin alteraciones. Corazón de tamaño normal. Grandes vasos mediastínicos de trayecto y calibre normales. No se observan linfonodos mediastínicos aumentados de tamaño. Adenopatía axilar derecha de 14mm de eje corto, de morfología conservada. Esqueleto torácico sin lesiones traumáticas ni infiltrativas evidentes.

Impresión:
Examen sin hallazgos patológicos. Algunos nódulos poligonales subpleurales de hasta 9mm de apecto radiologico no agresivo y , que impresionan como linfonodos.